Hallazgos:
Examen técnicamente adecuado, con buena opacificación de la arteria pulmonar y sus ramas. No se observan defectos de llene en el árbol arterial pulmonar compatibles con trombos. Tronco de la arteria pulmonar de 26 mm de diámetro. Cámaras cardiacas de tamaño conservado, con relación VD/VI < 1. Grandes vasos mediastínicos sin alteraciones. No se observan linfonodos mediastínicos aumentados de tamaño. Moderado a severo derrame pleural izquierdo, de mayor magnitud que en estudio previo. Leve a moderado derrame pleural derecho. Atelectasias pasivas bibasales. Atelectasia subsegmentaria lingular. Árbol traqueo-bronquial principal permeable. No se identifican imágenes de condensación ni nódulos pulmonares sospechosos. Esqueleto torácico sin lesiones. Sonda enteral. Ascitis.

Impresión:
Examen sin evidencias de tromboembolismo pulmonar. Derrame pleural bilateral, mayor izquierda, que determinan atelectasias pasivas bibasales, de mayor magnitud en estudio previo.